Hallazgos:
Árbol tráqueo-bronquial principal permeable. Tubo orotraqueal monobronquial derecho. Grandes vasos mediastínicos de trayecto y calibre normal. Pulmones hipoinsuflados. Han aparecido focos de condensación apical derecho, lóbulo medio y bibasales. Marcada disminución de la colección periprotésica y periaórtica en el mediastino, persistiendo pequeños lóculos con gas adyacente al tronco y arteria pulmonar izquierda. Ha disminuido el derrame pleural bilateral. Enfisema subcutáneo y dehiscencia de esternotomía con alteración de bordes óseos compatibles con osteomielitis. No se observa linfonodos mediastínicos aumentados de tamaño. Corazón aumentado de tamaño.

Impresión:
Disminución de las colecciones periaórticas y periprotésica. Dehiscencia de esternotomía con signos sugerentes de osteomielitis. Múltiples focos de condensación.